Tomografía computada de tórax

Hallazgos:
Contraste sub-óptimo en ramas segmentarias pulmonares, lo que disminuye la sensibilidad del examen. No se identifican defectos de llene endoluminales compatibles con trombos. Arteria pulmonar de calibre normal. La relación ventrículo derecho-ventrículo izquierdo es menor a 1 y no se observa desviación del tabique inter-ventricular hacia la izquierda. Aorta torácica de calibre y trayecto normal. Presenta placas ateromatosas calcificadas a nivel del arco aórtico. Corazón de tamaño normal. No se observa derrame pericárdico. Arbol tráqueo bronquial principal de calibre y trayecto conservado. Pulmones adecuadamente insuflados. Condensación y vidrio esmerilado en segmentos basales del lóbulo inferior izquierdo. Banda atelectásicas subsegmentarias bibasales. Derrame pleural leve a izquierda. No se observan adenopatías mediastínicas mayores a 10 mm. No se observa neumotórax. En los segmentos visibles del abdomen se identifica moderada a severa ascitis.

Impresión diagnóstica:
Examen negativo para tromboembolismo pulmonar. Condensación basal izquierda. Bandas atelectásicas subsegmentarias bibasales. Leve derrame pleural izquierdo. Moderada a severa ascitis.